Descripción de hallazgos: Árbol traqueo-bronquial permeable. Nódulo de aspecto sólido de 12 mm de diámetro mayor, de bordes bien definidos ubicado en el segmento basal anterior del lóbulo inferior derecho. Se mantienen áreas de leve reticulo intralobulillar de predominio bibasal y pequeñas bandas atelectásicas bilaterales mayores en el segmento basal anterior y lateral del lóbulo inferior derecho y en el lóbulo medio. Pequeñas zonas de vidrio esmerilado bilaterales. Elementos densos lineales en la periferia del lóbulo medio sugerentes de elementos de sutura. Persiste el nódulo hiliar derecho que impresiona corresponder a una adenopatía, de similar tamaño que en estudio anterior. Superficies pleurales y pericardio sin alteraciones. Corazón de tamaño normal. Grandes vasos mediastínicos de calibre y trayecto conservados. Placas ateromatosas calcificadas en la aorta, troncos arteriales supraaórticos y arterias coronarias. Lesión osteolítica del cuerpo esternal con patrón permeativo y destrucción cortical. Fracturas costales izquierdos antiguas. Adenopatías mediastínicas, la mayor de ellas subcarinal de 24 mm
Impresión diagnóstica: Nódulo sólido en lóbulo inferior derecho. Adenopatías hiliar derecha y mediastínicas. Lesión osteolítica esternal. Áreas de vidrio esmerilado bilaterales concordante con el antecedente de alveolitis extrínseca. Ateromatosis cálcica aórtica, tronco supraaórticos y coronarias.